Tomografía computada de tórax

Hallazgos:
Árbol tráqueo-bronquial principal permeable. Grandes vasos mediastínicos de trayecto y calibre normal. Pulmones bien insuflados. Opacidades en vidrio esmerilado bilaterales con distribución difusa, confluentes, más acentuadas en los lóbulos inferiores. Condensaciones lobulillares de almbos lóbulos inferiores. No se observa derrame pleural. Linfonodos mediastínicos aumentados en número y tamaño. Corazón de tamaño normal, sin derrame pericardico.

Impresión:
Opacidades bilaterales en vidrio esmerilado con condensaciones de ambos lóbulos inferiores compatibles con neumonia por P. jiroveci en el contexto clínico adecuado. Adenopatías mediastínicas.